TC de tórax

Hallazgos:
Aorta ascendente dilatada, mide 2,5 cm en el plano valvular, 3,7 cm en unión sinotubular, con un diámetro máximo de 5,1 cm en el tercio medio de la aorta ascendente. No se observan imágenes sugerentes de disección, ni hematomas intramurales. El arco aortico tiene un calibre de 2,8 cm. La aorta descendente presenta calibre y trayecto conservado, mide 2,5 cm. Tronco de la arteria pulmonar adecuadamente contrastado, de calibre normal. No se observan defectos de llene sugerentes de tromboembolismo pulmonar. Corazón de tamaño normal, en límite máximo. No se observa derrame pericárdico. Tráquea y bronquios principales permeables. No se observan focos de condensación pulmonar, derrame pleural ni neumotórax.

Impresión diagnóstica:
Aneurisma de la aorta ascendente sin signos de complicación aguda.